HALLAZGOS: Condensación y disminución de volumen en el segmento apical del lóbulo superior derecho con aspecto de secuela actínica. Moderado derrame pleural izquierdo con evidencia de engrosamiento pleural. Condensación y disminución de volumen de los segmentos lateral y posterior del lóbulo inferior izquierdo. Luego del uso de contraste endovenoso se observa una extensa área hipodensa en la lengüeta pulmonar condensada del lóbulo inferior. Adenopatía hiliar izquierda de 1.4 cm. de diámetro. En el territorio vascular pulmonar no se observan defectos de llene que sugieran tromboembolismo. Ateromatosis aórtica. Corazón de tamaño normal. No se observan linfonodos mediastínicos aumentados de tamaño. En los cortes abdominales destaca una lesión focal de 3.7 cm. de diámetro con un aspecto metastásico.
IMPRESIÓN: Examen sin evidencias de tromboembolismo pulmonar. Moderado derrame pleural izquierdo asociado a condensación y una adenopatía hiliar que plantean la posibilidad de un compromiso secundario. Lesión focal hepáticas de aspecto metastásico. Secuela de neumonitis actínica en el lóbulo superior derecho.